Hallazgos:
Árbol traqueo-bronquial principal permeable. No se observa imágenes de condensación. Han aumentado levemente las atelectasias subsegmentarias de ambos lóbulos inferiores y el derrame pleural bilateral, en comparación con estudio previo. No se observa nódulos pulmonares sospechosos. Corazón de tamaño normal. Pericardio sin alteraciones. Grandes vasos mediastínicos de trayecto y calibre normal. No se observan linfonodos mediastínicos aumentados de tamaño. Lesiones osteolíticas en cuerpo vertebral de T2, en la lámina derecha del cuerpo vertebral T4 y en el sexto arco costal anterior izquierdo, sin cambios. Persiste moderada cantidad de líquido libre peritoneal perihepático y periesplénico.

Impresión:
Leve aumento de atelectasias subsegmentarias bibasales y derrame pleural bilateral. Implantes osteolíticos vertebrales y costal izquierdo, sin cambios. Ascitis.